TC de tórax
Hallazgos: Tráquea y bronquios permeables, de calibre conservada. En el parénquima pulmonar se observa aumento de atenuación en vidrio esmerilado bilateral, difuso, con respeto parcial de la periferia pulmonar. No se observan focos de condensación. Bandas atelectásicas en la língula y en el lóbulo inferior izquierdo. Derrame pleural laminar bilateral. Grandes vasos mediastínicos de trayecto y calibre conservado. Artefactos de movimiento que limitan la medición del tronco de la arteria pulmonar. Corazón de tamaño normal. Leve cantidad de líquido pericárdico con engrosamiento de contorno liso. Linfonodos mediastínicos y supraclaviculares aumentados de tamaño con diámetros menores de 15 mm. Adenopatías axilares bilaterales.
Impresión: Extensos focos de atenuación en vidrio esmerilado bilateral que sugieren una hemorragia pulmonar. Derrame pleural laminar bilateral. Derrame pericárdico. Adenopatías mediastínicas y axilares bilaterales.